TOMOGRAFÍA COMPUTADA DE TÓRAX

DESCRIPCIÓN DE HALLAZGOS:
Vía aérea principal permeable. Signos de lobectomía inferior izquierda. No se observa focos de condensación. Nódulo sólido de 8 mm en el segmento lingular (imagen 162) y nódulo sólido parcialmente calcificado de 5 mm en el segmento posterior del lóbulo superior derecho (imagen 110), sin cambios. Otros nódulos bilaterales, más pequeños, también sin cambios. Imágenes aisladas enfisema centrolobulillar. Líquido pleural laminar residual izquierdo estable. Grandes vasos mediastínicos permeables y de calibre conservado. Placas de ateroma parcialmente calcificadas en la aorta descendente. Corazón de tamaño normal. Calcificaciones en arterias coronarias, no se observa derrame pericárdico. Algunos linfonodos mediastínicos, mayores de 10 mm. Pequeña hernia hiatal por deslizamiento. Esqueleto torácico sin lesiones destructivas.

IMPRESIÓN DIAGNÓSTICA:
Nódulos pulmonares bilaterales estables. Ateromatosis aortocoronaria. Hernia hiatal.